Hallazgos:
Aorta torácica permeable de calibre normal, sin imágenes parietales hiperdensas ni flap de disección. Orígenes de troncos supraaórticos, tronco celíaco y arteria mesentérica superior permeables. Tronco arteria pulmonar de calibre normal. No se observantrombos en sus ramas principales. Corazón de tamaño normal. Linfonodos mediastínicos de tamaño normal. Vía aérea principal permeable, con algunas secreciones en el lumen del bronquio fuente izquierdo. No se observa focos de condensación ni nódulos pulmonares sospechosos. No se observa derrame pleural. Esqueleto torácico sin lesiones destructivas.

Impresión diagnóstica:
Sin hallazgos patológicos.